TOMOGRAFÍA COMPUTADA DE TÓRAX
HALLAZGOS: Árbol traqueo-bronquial principal permeable. No se observan imágenes de condensación ni nódulos mayores a 4 mm. Derrame pleural bilateral, moderado a izquierda y leve a derecha, con atelectasias pasivas parciales de lóbulos inferiores. Leve derrame pericárdico. Corazón de tamaño normal. Catéter PICC-line izquierdo, con extremo distal en aurícula derecha. Grandes vasos mediastínicos de trayecto y calibre normales. No se observan linfonodos mediastínicos aumentados de tamaño. Esqueleto torácico sin lesiones traumáticas ni infiltrativas evidentes. Nódulo tiroideo izquierdo.
IMPRESIÓN DIAGNÓSTICA: Derrame pleural bilateral, mayor a izquierda, con atelectasias pasivas secundarias. Leve derrame pericárdico.